INFORME DE TC DE TÓRAX
HALLAZGOS: Prótesis valvular aórtica y de aorta ascendente. El trombo hipodenso de la aorta ascendente no ha variado en morfología ni extensión. Orígenes de los troncos supraaórticos, tronco celíaco, arteria mesentérica superior y arterias renales permeables y de calibre normal. Arteria vertebral derecha hipoplásica, como variante anatómica. Orígenes de las arterias coronarias permeables. Aorta descendente calibre normal. Cámaras cardíacas de tamaño normal. Aumento de grosor de las paredes del VI. No se observa derrame pericárdico. Tronco arterial pulmonar de calibre normal, permeable. No se observa derrame pleural. Vía aérea principal permeable. No se observa condensaciones ni nódulos sospechosos. Retículo subpleural bilateral de predominio basal, estable. Esqueleto torácico sin lesiones infiltrativas. Alambres de esternotomía continuos. Electrodos epicárdicos. Material hiperdenso de esclerosis en la región cardial. No se observa adenopatías mediastínicas. Pequeña cicatriz cortical renal derecha.
IMPRESIÓN: Control de prótesis aorta ascendente y de válvula aórtica, con estabilidad del trombo de la aorta ascendente. Resto del estudio sin cambios significativos.